Informe de TC de tórax
Hallazgos: Gran masa cervical con densidad partes blandas y algunas áreas de menor densidad de aspecto líquido, con extensión intratorácica a mediastino anterior y medio, que impresiona depender del la glándula tiroides, rodea e invade la tráquea, determinando severa estenosis en una extensión de 55 mm desde el nivel de T1 a T3, especialmente a nivel de la plataforma superior de T2, donde tiene un diámetro transverso de 3,5 mm. También invade el esófago cervical, contacta la pleura apical derecha, y rodea el tronco arterial braquiocefálico y sus ramas, especialmente la AC común derecha y comprime la vena yugular interna derecha. También contacta el plano cutáneo cervical anterior y la cara anterior de cuerpos vertebrales cérvico dorsales. Bronquios fuentes permeables. Leve dilatación bronquiolar en el lóbulo inferior izquierdo. Atelectasias subsegmentaria basales derechas. Opacidad nodular de aproximadamente 11 mm en el segmento basal anteromedial del lóbulo inferior izquierdo (imagen 218). Leve derrame pleural derecho. Como variantes anatómicas se observa fisuras accesoria de la vena ácigos y en el lóbulo inferior derecho. Resto de los grandes vasos mediastínicos de trayecto y calibre normal, con ateromatosis cálcica aórtica y supraaórtica. Corazón de tamaño aumentado por dilatación de la aurícula izquierda, no se observa derrame pericárdico. Ateromatosis cálcica coronaria. Suturas metálicas de by-pass coronario No se observa adenopatías hiliares ni mediastínicas. No se observa lesiones óseas destructivas en el esqueleto torácico. Alambres metálicos de esternotomía en línea media continuos. Electrodos epicárdicos. Clips metálicos en lecho vesicular.
Impresión: Gran masa cervical con extensión intratorácica de aspecto neoplásico, con las características descritas. Leve derrame pleural derecho. Opacidad nodular del lóbulo inferior izquierdo, de naturaleza indeterminada. Ateromatosis cálcica de la aorta, vasos supraaórticos y coronarias. Dilatación auricular izquierda.